TC de tórax
Hallazgos: Árbol traqueo-bronquial principal permeable. No se observa imágenes de condensación. Los nódulos pulmonares que se controlan, localizados en el LSD (imágenes 141 y 86) y en el segmento ápico - posterior del LSI (imágenes 53 y 61), no muestran cambios significativas. Opacidades reticulares y bronquiectasias por tracción basales bilaterales, más acentuadas a derecha, sin variaciones. Superficies pleurales y pericardio sin alteraciones. Corazón de tamaño normal, cavidades derechas aumentadas de tamaño. Dilatación de la aorta ascendente hasta 44 mm, sin cambios. Resto de los vasos mediastínicos de trayecto y calibre habitual. No se observa linfonodos mediastínicos aumentados de tamaño. Esqueleto torácico sin lesiones traumáticas ni infiltrativas evidentes. Nódulos tiroideos derechos de similares características. Esófago - entero anastomosis amplia, sin masas adyacentes.
Impresión diagnóstica: Nódulos pulmonares bilaterales sin cambios significativos. Dilatación de aorta ascendente. Dra. [NOMBRE] S TARGET No hay. LESIONES NO TARGET Nº Órgano Subsitio Medidas 1 Pulmón LSI Presente (8 mm; imagen 61). Estable 2 Pulmón LSD Presente (4 mm; imagen 142). Estable 3 Pulmón LSI Presente (7 mm; imagen 53). Estable LESIONES NUEVAS No hay.